Informe de TC de tórax
Hallazgos: Se obtuvo adecuada representación del tronco y las ramas de la arteria pulmonar. No se observa defectos de llene, ramas ocluidas ni estenóticas. El tronco de la arteria pulmonar es de calibre normal. La relación de diámetro VD y VI es menor a 1. En el parénquima pulmonar se observa dos pequeñas opacidades periféricas en el lóbulo inferior derecho, que pueden corresponder a secuelas de infarto. La atenuación del resto del parénquima es homogénea. Las arterias bronquiales son de calibre normal. La aorta torácica presenta una leve dilatación a nivel del istmo compatible con huso aórtico (variante anatómica). No hay adenopatías mediastínicas. No hay derrame pleural ni pericárdico.
Impresión diagnóstica: Examen sin evidencias de tromboembolismo pulmonar. Dos pequeñas imágenes secuelares del parénquima pulmonar en lóbulo inferior derecho.